TC de tórax

Hallazgos:
Árbol traqueo bronquial principal permeable. Enfermedad pulmonar intersticial fibrosa con patrón consistente con UIP, que ha progresado respecto a examen previo, se observa aumento de las bronquiectasias por tracción y bronquiolectasias en ambos lóbulos superiores, más acentuado a derecha. También han aumentado las áreas de panal en ambos lóbulos inferiores, más acentuado en segmentos posteriores. Nódulo del segmento superior del LII, sin cambios. No se observa derrame pleural ni neumotórax. Corazón aumentado de tamaño con calcificación del anillo mitral. No se observa derrame pericárdico. Vasos mediastínicos de trayecto y calibre conservado. Calcificaciones parietales en aorta y coronarias. No se observa linfonodos aumentados de tamaño. Pequeña hernia hiatal. No se identifica lesiones óseas destructivas. Espondilosis dorsal. Dispositivo marcapaso con cables continuos con sus extremos distales ubicados en aurícula y ventrículo derecho.

Impresión:
Enfermedad pulmonar intersticial fibrosa con patrón consistente con UIP, que ha progresado respecto al estudio previo. Nódulo pulmonar izquierdo sin cambios. Pequeña hernia hiatal. Ateromatosis aórtica y coronaria.